Tomografía computada de tórax

Hallazgos:
Aorta ascendente y cayado aórtico de calibre normal y permeables. Disección aórtica conocida con origen distal al nacimiento de la subclavia izquierda y que se extiende hasta a la aorta abdominal infrarrenal con ambos lúmenes permeables sin cambios significativos en su extensión ni en su diámetro. Se identifican tres puntos de entrada-reentrada en aorta torácica y uno en aorta abdominal. La aorta descendente mide 28 x 26 mm en su porción proximal y 35 x 27 mm previo al hiato esofágico. Troncos supraaórticos permeables de calibre conservado, sin signos de disección. Ateromatosis aórtica, supraaórtica y de arterias coronarias. Arteria pulmonar de 30 mm. sin cambios. Corazón de tamaño normal, sin derrame pericárdico. No observo adenopatías mediastínicas. Vía aérea central permeable. No se observan focos de condensación. Nódulos sólidos subpleurales derechos de hasta 7 mm (imágenes 53, 106, 165, 176, 179, 217 y 231) sin cambios. No se observa derrame pleural ni neumotórax. No identifico lesiones óseas de aspecto agresivo. Clips quirúrgicos en lecho vesicular. Quiste simple derecho de 20 mm.

Impresión:
Disección aórtica tipo B sin variaciones significativos. Nódulos pulmonares derechos sin cambios.